TC DE TÓRAX
HALLAZGOS: Árbol tráqueo-bronquial principal permeable. Bronquio traqueal para el lóbulo superior derecho como variante. Bronquio cardíaco accesorio. Traqueocele sin signos de complicación. Pulmones sin imágenes de condensación. Ha aparecido una opacidad nodular en vidrio esmerilado de 6 mm en el segmento anterior del lóbulo inferior derecho (imagen 188). Atelectasias subsegmentarias bibasales. Superficies pleurales y pericardio sin alteraciones. No se observa derrame pleural. Restantes grandes vasos mediastínicos de calibre normal. Vena cava superior izquierda persistente. Ausencia de la vena braquiocefálica izquierda. Corazón de tamaño normal. No se observa linfonodos mediastínicos aumentados de tamaño. Esófago dilatado en su tercio proximal, lateralizado a derecha, con contenido líquido, sin cambios. No se observan lesiones óseas traumáticas ni destructivas. Fusión de los arcos de la cuarta y quinta costillas derechas.
IMPRESIÓN DIAGNÓSTICA: Nódulo en vidrio esmerilado del lóbulo inferior derecho, indeterminado. Puede ser controlado entre 6 a 8 semanas para determinar eventual origen inflamatorio infeccioso. Resto sin cambios.